Hallazgos:
Examen con artefacto de movimiento, lo que limita el rendimiento. Árbol tráqueo-bronquial principal permeable. Grandes vasos mediastínicos de trayecto y calibre normal. Calcificaciones parietales de la aorta, troncos supraaórticos y coronaria izquierda. Bilateralmente, mayor a derecha se observa múltiples infiltrados nodulares irregulares de ubicación peribronquial.. Engrosamiento septal interlobulillar difuso, más evidente en los lóbulos superiores, de contorno liso. En base derecha se observa condensación atelectásica subsegmentaria. Derrame pleural leve a derecha y laminar a izquierda. Linfonodos mediastínicos e hiliares levemente aumentados de tamaño. Corazón aumentado de tamaño. En abdomen visible se observan aumento del número de linfonodos en el tronco celiaco. Catéter venoso central en vena cava superior.

Impresión:
Signos de edema pulmonar. Derrame pleural laminar a izquierda y leve a derecha. Ateromatosis cálcica de la aorta, troncos supraaórticos y coronaria izquierda.